Tomografía computada de tórax
Descripción de hallazgos: Insuflación pulmonar adecuada. No se identifican nódulos pulmonares. Finas imágenes lineales con aspecto de atelectasias subsegmentarias en los lóbulos inferiores. Arbol traqueobronquial principal permeable. Remanente tímico en mediastino anterior. Estructuras vasculares mediastínicas sin alteraciones. Catéter de quimioterapia con su extremo distal en vena cava superior. No se observa linfonodos mediastínicos aumentados de tamaño. Cámaras cardiacas de tamaño normal.
Impresión: Examen sin evidencias de diseminación intratorácica en su enfermedad de base.